TC de tórax

Hallazgos:
Traquea y bronquios permeables, de calibre normal. Parénquima pulmonar de estructura conservada, sin nódulos ni focos de condensación. Superficies pleurales normales. Grandes vasos de trayecto y calibre conservado. Corazón de tamaño normal. Linfonodos mediastínicos e hiliares normales.

Impresión:
Examen sin hallazgos significativos.